TC de tórax

Hallazgos:
Árbol traqueo -bronquial principal permeable. No se observan imágenes condensación. Pequeños nódulos bilaterales menores de 4 mm (a derecha imágenes 144 y 206, a izquierda imágenes 225, 232, 251, 253, 283) y de morfología triangular o aplanados, que pueden corresponder a linfonodos intrapulmonares. Nódulo calcificado de 9 mm apical izquierdo con discreta retracción pleural de aspecto cicatricial, benigno Finas atelectasias bibasales y en banda en la língula. Pericardio sin alteraciones. No se observa derrame pleural. Corazón de tamaño normal. Escasas calcificaciones en vasos coronarios. Grandes vasos mediastínicos de calibre y trayecto normales. No se observan linfonodos mediastínicos aumentados de tamaño. Esqueleto torácico sin lesiones de aspecto infiltrativas evidentes. Cambios degenerativos en columna dorsal.

Impresión:
Ateromatosis de vasos coronarios. Nódulo calcificado apical izquierdo, benigno.